TOMOGRAFÍA COMPUTADA DE TÓRAX

ANTECEDENTES:
Fracturas costales múltiples, contusión pulmonar. Se compara con tomografía del 28 de diciembre de 2017.

DESCRIPCIÓN DE HALLAZGOS:
Vía aérea principal permeable. Han disminuido significativamente los focos de vidrio esmerilado del pulmón derecho, actualmente se observa atelectasias subsegmentarias en los segmentos apical y posterior del lóbulo superior y en el lóbulo inferior. Pequeños nódulos calcificados apicales derechos, benignos. Campo pulmonar izquierdo sin alteraciones. Derrame pleural derecho leve, con densidad algo mayor que el agua. Se ha resuelto el neumotórax derecho. Grandes vasos mediastínicos sin alteraciones. No se observa signos de sangrado activo en el tórax. Corazón de tamaño normal. No se observa derrame pericárdico ni trombos intracavitarios. No se observa adenopatías mediastínicas. Persisten las fracturas costales derechas, con mayor desplazamiento e impactación de los segmentos óseos respecto a examen previo, especialmente del sexto al noveno arcos, p.ej., en el octavo arco hay cabalgamiento completo mientras que en tomografía previa había contacto de aproximadamente un 25% entre las superficies óseas fracturadas. Cálculo calcificado en el lumen vesicular.

IMPRESIÓN:
Leve hemotórax derecho. Resolución del neumotórax derecho. Mayor impactación y desplazamiento de las fracturas costales derechas. Resto sin cambios significativos.